INFORME DE TC DE TÓRAX

DESCRIPCIÓN DE HALLAZGOS:
Vía aérea central permeable. Escasas secreciones en tráquea proximal. Dilataciones bronquiales en lóbulos inferiores, língula y segmento apicoposterior del LSI. Múltiples opacidades en vidrio esmerilado de distribución predominantemente periférica, asociadas a engrosamiento septal dando aspecto de empedrado, que compromete todos los lóbulos pulmonares, los inferiores en mayor magnitud. Se asocia a condensaciones en el aspecto posterior y otras peribroncovasculares de los lóbulos inferiores y en segmento apicoposterior del LSI, las que determinan disminución de volumen y bronquielectasias. Enfisema centroacinar leve. No se observa derrame pleural. Corazón de tamaño normal. Calcificaciones coronarias. Leve derrame pericárdico. Dilatación de la aorta ascendente hasta 41 mm en este estudio no gatillado. Restantes grandes vasos de calibre normal. Aorta elongada con placas de ateroma cálcica perietales de su porción descendente. Adenopatías paratraqueales inferiores de hasta 12 mm. Disminución de la densidad hepática. No se observa lesiones óseas de aspecto agresivo. Cambios degenerativos multisegmentarios, de predominio cervical bajo con acuñamiento de C6.

IMPRESIÓN:
Hallazgos pulmonares altamente sugerentes de neumonía por COVID-19, con focos de condensación con algunas características imagenológicas descritas en neumonía organizada. Adenopatías mediastínicas de aspecto reactivo. Leve enfisema pulmonar. Leve derrame pericárdico. Dilatación de la aorta ascendente. Ateromatosis aortocoronaria. Esteatosis hepática.